Informe de TC de tórax
Descripción de hallazgos: Examen limitado por presencia de artefactos de movimiento respiratorio. Árbol tráqueo-bronquial principal permeable. Dilatación y engrosamiento parietal de bronquios en ambas bases pulmonares, mayor hacia la derecha. Significativa disminución del nódulo pulmonar ubicado en el segmento lateral del lóbulo inferior derecho, donde en su lugar tenue de vidrio esmerilado, que se extiende a los segmentos basales posteriores y anteriores. Patrón de atenuación en mosaico lóbulo inferior derecho. No se observan imágenes de condensación ni nódulos de aspecto sospechoso. Corazón aumentado de tamaño. No se observa derrame pericárdico. Elongación del arco aórtico con acodadura a nivel de la emergencia de la arteria subclavia izquierda, con una estenosis relativa del lumen a ese nivel, sin cambios respecto al examen previo. Aneurisma sacular a nivel del istmo de 14 mm de diámetro. Resto de grandes vasos mediastínicos sin alteraciones. Adenopatías hiliares derechas, sin cambios respecto a examen previo. No se observan linfonodos mediastínicos mayores de 10 mm. Alteraciones de la columna dorsal, con disminución de la altura del aspecto posterior de T11, sin variaciones significativas
Impresión: Significativa resolución de nódulo en lóbulo inferior derecho. Pequeñas bronquiectasias bibasales y signos de posible bronquoiolitis constrictiva del LID Disminución de altura del cuerpo vertebral de T11. Resto del examen sin cambios.